Tomografía computada de tórax
Descripción de hallazgos: Árbol tráqueo-bronquial principal permeable. Atelectasias subsegmentarias en ambos lóbulos inferiores, mayores a izquierda. No se observan imágenes de condensación. Superficies pleurales y pericardio sin alteraciones. Aorta ascendente de 31 mm de diámetro, aorta descendente de 23 mm de diámetro, tronco de la arteria pulmonar de 27 mm de diámetro. Todos los valores en rango normal. Corazón de tamaño normal. Linfonodos mediastínicos de tamaño normal. Esqueleto torácico sin lesiones. Escaso líquido libre perihepático.
Impresión diagnóstica: Bandas atelectásicas bilaterales.